Informe de TC de tórax
Hallazgos: Árbol traqueo-bronquial principal permeable, con secreciones en bronquios para los segmentos basales del lóbulo inferior izquierdo. Tubo endotraqueal con extremo distal a 36 mm de la carina. Pulmones hipoinsuflados, sin imágenes de condensación ni nódulos sospechosos evidentes. Atelectasias subsegmentarias de ambos lóbulos inferiores, de predominio en porciones declives, asociadas a tenues opacidades en vidrio esmerilado adyacentes. No se identifica derrame pleural ni neumotórax. Corazón de tamaño normal, sin derrame pericárdico. Grandes vasos mediastínicos de trayecto y calibre normales. No se observan linfonodos mediastínicos, hiliares ni axilares aumentados de tamaño. Esqueleto torácico sin lesiones infiltrativas ni traumáticas.
Impresión: Atelectasias subsegmentarias bibasales asociadas a tenues opacidades pulmonares, que pudiesen estar en contexto de fenómenos hipoventilatorios. Secreciones en bronquios segmentarios basales izquierdos.